INFORME DE TC DE TÓRAX

DESCRIPCIÓN DE HALLAZGOS:
Árbol traqueo-bronquial principal permeable. Sutura de densidad metálica en segmento apicoposterior izquierdo. Pulmones adecuadamente insuflados, sin imágenes de condensación. Cambios quirúrgicos con elementos de sutura en la región apical izquierda. No se observan lesiones nodulares a este nivel. Nódulo en el segmento basal lateral derecho de 6 mm (imagen 128) y nódulo parcialmente calcificado en el lóbulo medio, benigno. Superficies pleurales y pericardio sin alteraciones. Corazón de tamaño normal. Grandes vasos mediastínicos de trayecto y calibre normales. Reservorio de quimioterapia en plano subcutáneo pectoral derecho con extremo en vena cava inferior. No se observan linfonodos mediastínicos aumentados de tamaño. Esqueleto torácico sin lesiones traumáticas ni infiltrativas evidentes.

IMPRESIÓN:
Nódulo pulmonar basal derecho naturaleza indeterminada.